HALLAZGOS:
En el parénquima pulmonar se observa un patrón parenquimatoso de aspecto reticular periférico caracterizado por opacidades lineales irregulares, bronquiectasias y bronquiolectasias por tracción, algunas zonas de panalización, con aumento de densidad en vidrio esmerilado en las mismas áreas de las alteraciones descritas previamente, compatible con una fibrosis pulmonar secundaria a colagenopatía . No se observan nódulos pulmonares. Superficies pleurales normales. Grandes vasos de configuración y calibre conservado. El tronco de la arteria pulmonar mide 2.5 cm. Dilatación y contenido líquido en el esófago. No se observan linfonodos hiliares o mediastínicos aumentados de tamaño.

IMPRESIÓN:
Hallazgos compatibles con enfermedad pulmonar intersticial secundaria a colagenopatía. Dilatación esofágica.